Hallazgos:
Tráquea y bronquios fuentes permeables, de calibre conservado. No se observan nódulos, condensaciones, derrame pleural ni neumotórax. No se observa linfonodos mediastínicos mayores de 10 mm. Corazón de tamaño normal. Sin derrame pericárdico. Grandes vasos mediastínicos de calibre y trayecto normal. Tronco de la arteria pulmonar mide 27 mm. Esqueleto torácico sin lesiones infiltrativas. Espondilosis dorsal leve. Reservorio de quimioterapia en región pectoral derecha con extremo distal en unión cavo auricular.

Impresión diagnóstica:
Control de cáncer testicular sin evidencia diseminación torácica.